Tomografía computada de tórax

Hallazgos:
Árbol traqueobronquial principal permeable. Múltiples opacidades en vidrio esmerilado y focos de condensación, bilaterales y en todo los lóbulos, de predominio periférico, peribroncovascular y mayor en los lóbulos inferiores. No se observan nódulos sospechosos. Mínimo derrame pleural bilateral. Corazón de tamaño normal. Superficie pericárdica sin alteraciones. Grandes vasos mediastínicos de trayecto y calibre conservados. Pequeñas placas de ateroma calcificadas en la aorta descendente. No se observan linfonodos mediastínicos mayores de 10 mm. En el esqueleto torácico no se observan lesiones óseas destructivas.

Impresión:
Opacidades pulmonares multifocales en vidrio esmerilado y focos de condensación, puede estar en contexto de cuadro inflamatorio - Infeccioso, considerar infección por COVID en diagnostico diferencial. Mínimo derrame pleural bilateral. Ateromatosis aórtica.